Tomografía computada de tórax

Descripción de hallazgos:
Examen limitado por parámetros técnicos. Árbol traqueo-bronquial principal permeable. TOT con su extremo distal a 3 cm de la carina. Catéter venoso central yugular bilateral con sus extremos distales en vena cava superior. Sonda enteral en esófago con su extremo distal en estómago. Pulmones hiponsuflados, con focos de condensación y disminución de volumen en ambos lóbulos inferiores. No se observan derrame pleural. Pericardio sin alteraciones. Corazón de tamaño aumentado. Grandes vasos mediastínicos de trayecto y calibre normales. No se observan linfonodos mediastínicos aumentados de tamaño. Esqueleto torácico sin lesiones.

Impresión diagnóstica:
Focos de condensación y atelectasia parcial en ambos lóbulos inferiores.